Informe de TC de tórax

Hallazgos:
Árbol traqueo-bronquial principal permeable. Escasas secreciones traqueales. No se observan imágenes de condensación ni nódulos sospechosos. Trazas de enfisema pulmonar. Superficies pleurales y pericardio sin alteraciones. Corazón de tamaño normal. Tenues calcificaciones coronarias. Grandes vasos mediastínicos de calibre y trayecto conservado. No se observan adenopatías mediastínicas. Esqueleto torácico sin lesiones traumáticas ni infiltrativas evidentes. Pequeños nódulos tiroideos derechos de hasta 6 mm.

Impresión:
Examen negativo para diseminación torácica. Trazas de enfisema pulmonar. Ateromatosis de vasos coronarios. Nódulos tiroideos.